TC de tórax

Descripción de hallazgos:
Tiroides aumentada de tamaño, con nódulos bilaterales, con extensión mediastínica del lóbulo izquierdo, alcanzando el borde superior del arco aórtico, comprime la tráquea cervical, con un lumen de 6 mm de diámetro en su porción más estenótica (80% de estenosis estimada). Bronquios principales permeables. En el parénquima pulmonar no se identifican focos de condensación. Nódulos sólidos de 3 mm localizados en el segmento basal lateral del lóbulo inferior derecho (Imagen 182 y 186). Opacidad pulmonar alargada en el segmento basal posterior del lóbulo inferior derecho, que puede ser atelectásica. Contornos pleurales y pericardio sin alteraciones. Corazón de tamaño normal. Grandes vasos mediastínicos permeables y de diámetro conservado. Ateromatosis parcialmente calcificada de las coronarias, arco aórtico, aorta descendente y origen de los vasos supraaórticos. Nódulo con densidad tejido adiposo en el mediastino visceral superior, presenta una fina cápsula, impronta la pared anterolateral izquierda del esófago suavemente, está ubicado a la altura del arco aórtico, mide aproximadamente 13 x 11 x 40 mm. No se observan lesiones óseas traumáticas ni destructivas. Cambios degenerativos vertebrales.

Impresión:
Bocio nodular endotorácico. Pequeños nódulos pulmonares del lóbulo inferior derecho, de naturaleza indeterminada. Ateromatosis aortocoronaria. Nódulo de estirpe lipomatosa mediastínico superior, posiblemente lipoma.